Informe de TC de tórax
Descripción de hallazgos: Árbol tráqueo bronquial principal permeable. No se identifican focos de condensación ni nódulos pulmonares sospechosos. Opacidades nodulares basal derecha sin cambios los controles. Superficies pleurales y pericardio sin alteraciones. Corazón de tamaño normal. Grandes vasos mediastínicos de calibre y trayecto habituales. Tenue ateromatosis aórtica. No se identifican linfonodos mediastínicos mayores de 10 mm. Esqueleto torácico sin lesiones infiltrativas. Hemangiomas hepáticos, adenoma suprarrenal izquierdo y nódulos tiroideos bilaterales, sin cambios.
Impresión: Examen sin cambios al comparar con estudios previos. Mínima ateromatosis aórtica.